DESCRIPCIÓN DE HALLAZGOS:
Artefacto de movimiento respiratorio que limita la evaluación. Tráquea y bronquios principales permeables. Engrosamiento bronquial difuso y algunas secreciones en bronquios fuentes y ramas segmentarias basales derechas. No se identifican focos de condensación ni nódulos mayores de 5 mm. Nódulo calcificado basal derecho, benigno. Bandas atelectásicas en ambos lóbulos inferiores, algo mayores en base izquierda. Quistes enfisematosos aislados. No se observa derrame pleural. Pericardio sin alteraciones. Dilatación del tronco la arteria pulmonar que mide hasta 34 mm. Restantes grandes vasos mediastínicos de calibre y trayecto conservados. Escasas placas calcificadas aórticas. Corazón de tamaño normal. Calcificaciones en vasos coronarios izquierdos. No se observan adenopatías mediastínicas. Esqueleto torácico sin lesiones destructivas ni infiltrativas evidentes. Cambios degenerativos en columna dorsal.

IMPRESIÓN:
Ateromatosis aortocoronaria. Dilatación del tronco arterial pulmonar. Mínimo enfisema pulmonar.